Informe de TC de tórax
Hallazgos: Aorta torácica de calibre y trayecto conservados en todos sus segmentos. La aorta ascendente mide 30mm y la aorta descendente mide 23mm. No se observan dilataciones aneurismáticas, flap de disección ni trombos. Arteria subclavia derecha aberrante como variante. Discretas placas ateromatosas parcialmente calcificadas en el arco aórtico y aorta descendente. No se observan defectos de llene en el árbol arterial pulmonar compatibles con trombos. Tronco de la arteria pulmonar de 22 mm de diámetro. Cámaras cardiacas de tamaño conservado, con relación VD/VI < 1. Linfonodos mediastínicos de tamaño normal. Superficies pleurales y pericardio sin alteraciones. Árbol traqueo-bronquial principal permeable. Pulmones sin imágenes de condensación ni nódulos mayores a 3mm. Tenue vidrio esmerilado en regiones posteriores, probablemente por decúbito. Pequeña hernia de Morgagni Esqueleto torácico sin lesiones. Incidentalmente, vía biliar intra y extrahepática dilatada, mide 9mm en el colédoco pancreático sin factor obstructivo evidente, clips quirúrgicos en lecho vesicular. Imágenes hipodensas renales corticales bilaterales, no caracterizables en este estudio.
Impresión: Examen sin evidencias de tromboembolismo pulmonar actual o enfermedad aórtica aguda.